INFORME DE TC DE TÓRAX
HALLAZGOS: Vía aérea principal permeable. Condensaciones peribroncovasculares y atelectasia parcial en los lóbulos inferiores. Pequeño foco de relleno alveolar peribroncovascular en el lóbulo superior derecho. Vidrio esmerilado parcheado bilateral de predominio perihiliar, mayor en los lóbulos superiores. No se observa engrosamiento septal ni nódulos sospechosos. Nódulo sólido de 5 mm en el segmento lateral del lóbulo medio. Derrame pleural laminar izquierdo. Grandes vasos del mediastino calibre conservado. Corazón de tamaño normal. No se observa derrame pericárdico. Linfonodos mediastínicos menores de 10 mm. Signos de edema del tejido subcutáneo de la pared torácica. Esqueleto torácico sin lesiones infiltrativas. Signos de daño hepático crónico asociados a severa cantidad de líquido libre peritoneal.
IMPRESIÓN: Vidrio esmerilado y condensaciones bilaterales, que pueden ser de origen inflamatorio - infeccioso. Derrame pleural laminar izquierdo. Pequeño nódulo pulmonar del lóbulo medio de naturaleza indeterminada.